Hallazgos: Se obtiene adecuada opacificación de contraste de la aorta y vasos supraaórticos. Aorta permeable, de calibre y trayecto conservado, sin imágenes endoluminales sugerentes de disección aórtica. Árbol tráqueo-bronquial principal permeable. Grandes vasos mediastínicos de trayecto y calibre normal. Como variante anatomica arteria vertebral izquierda se origina de arco aortico directamente. Pulmones bien insuflados, sin sombras de condensación ni nódulos. No se observa derrame pleural. No se observa linfonodos mediastínicos aumentados de tamaño. Corazón de tamaño normal. En higado incidentalemente disminución difusa de la densidad compatible con infiltración gfrasa. Lesion focal en segmento II, se realce similar a los vasos sanguineos hepaticos, mide 2 cm.
Impresión: TC de torax sin hallazgos de significado patologico. Esteatosis hepatica difusa. Lesion focal hepatica compatible con hemangioma.